TC de tórax
Hallazgos: Árbol traqueobronquial principal permeable. Algunas bronquiectasias cilíndricas en los lóbulos inferiores. Pulmones adecuadamente insuflados, no se observa foco de condensación. Discretas opacidades reticulares con algunas bronquiectasias por tracción en relación a osteofitos de cuerpos vertebrales dorsales medios. Leve engrosamiento septal periférico en lóbulo medio y língula, inespecífico. Superficie pleural y pericárdica sin alteraciones. Corazón de tamaño normal. Grandes vasos mediastínicos de trayecto y calibre normal. Ateromatosis de vasos supra aórticos, aorta y vasos coronarios. No se observa linfonodos mediastínicos aumentados de tamaño. Esqueleto óseo torácico sin lesiones traumáticas o infiltrativas. Calcificaciones en la pared vesicular y pequeño cálculo calcificado en el lumen. Lesión focal hepática en el lóbulo derecho, concordante con el antecedente clínico.
Impresión: Bronquiectasias bibasales. Ateromatosis aortocoronaria. Colelitiasis y vesícula en porcelana.